Tomografía computada de tórax
Descripción de hallazgos: Examen técnicamente adecuado, con buena opacificación de la arteria pulmonar y sus ramas. Defectos de llene en rama subsegmentaria de la arteria pulmonar para el segmento anterior del lóbulo superior derecho. Tronco de la arteria pulmonar de 23 mm de diámetro. Corazón de tamaño aumentado, con relación VD/VI < 1. No se observa derrame pericárdico. Calcificaciones de anillo valvular aórtico y de arterias coronarias. Aorta de calibre normal, con placas de ateroma mixtas. No se observan linfonodos mediastínicos mayor de 10 mm ni adenopatías hiliares. Leve derrame pleural derecho. Árbol traqueo-bronquial principal permeable. Bandas atelectásicas en lóbulos superior e inferior derecho. Hígado de contorno micronodular asociado a esplenomegalia.
Impresión: Tromboembolismo pulmonar subsegmentario derecho. Leve cardiomegalia. Leve derrame pleural derecho. Bandas atelectásicas en lóbulos superior e inferior derecho. Signos de daño hepático crónico con hipertensión portal dada esplenomegalia.